Tomografía computada de tórax

Hallazgos:
En el territorio vascular pulmonar no se observan defectos de llene que sugieran tromboembolismo. El tronco de la arteria pulmonar es de calibre normal, mide 19 mm. Corazón de tamaño normal. La relación VD - VI es menor de 1. Leve cantidad de líquido pericárdico. Aorta torácica de trayecto y calibre conservado. No se observan linfonodos hiliares o mediastínicos aumentados de tamaño. Leve derrame pleural bilateral, simétrico. Atelectasia pasiva de lóbulos inferiores asociado al derrame. No se observan focos de condensación ni nódulos sospechosos. No se identifican lesiones óseas.

Impresión:
Examen sin hallazgos sugerentes tromboembolismo pulmonar o sobrecarga ventricular derecha. Leve derrame pleural bilateral. Atelectasia pasiva de lóbulos inferiores asociado al derrame.